Informe de TC de tórax

Descripción de hallazgos:
Neumotórax izquierdo tabicado, de menor tamaño, con re-expansión de gran parte del pulmón izquierdo. Engrosamiento pleural y material de pleurodesis bibasal. No se observa derrame pleural. Árbol traqueo-bronquial principal permeable. Opacidad nodular periférica basal posterior derecha de mayor tamaño, marginada por vidrio esmerilado, de 12 mm aproximadamente (medía 5 mm). Persiste nódulo paracisural derecho y nódulos basales derechos, sin cambios significativos de tamaño. No se observa adenopatías mediastínicas ni hiliares. Reservorio de QT pectoral derecho con extremo distal del catéter en aurícula izquierda, sin cambios. El nódulo sólido del tejido adiposo paracardíaco izquierdo descrito en examen previo, actualmente presenta densidad líquida, sin variación de tamaño. Han aparecido adenopatías axilares y retropectorales derechas agrupadas de hasta 16 mm. Resto sin cambios que consignar.

Impresión diagnóstica:
Significativa disminución del neumotórax tabicado izquierdo. Aparición de adenopatías axilares y retropectoral derechas. Significativo aumento de tamaño de opacidad nodular del lóbulo inferior derecho, pudiera ser de origen inflamatorio o neoplásico.